Tomografía computada de tórax

Hallazgos:
Árbol traqueo-bronquial principal permeable. No observo imágenes de condensación. Bandas atelectásicas izquierdas. Nódulo pulmonar sólido basal posterior en el lóbulo inferior derecho de 6 mm (imagen 217). Algunas pequeñas opacidades nodulares de morfología poligonal o triangular en el lóbulo inferior derecho (imágenes 164 y 127), pericisurales izquierdas (imágenes 151 y 148) y en lóbulo inferior izquierdo (imagen 205), con el aspecto de linfonodos intrapulmonares. Pequeños granulomas calcificados derechos, benignos. No se observa derrame pleural. Pericardio sin alteraciones. Corazón de tamaño normal. Calcificaciones en vasos coronarios. Grandes vasos mediastínicos permeables y de calibre normal. Placas ateromatosas parcialmente calcificadas en aorta y en troncos supraaórticos. Elongación de los vasos supraaórticos. No se observan linfonodos mediastínicos aumentados de tamaño. Esqueleto torácico sin lesiones infiltrativas evidentes. Fractura con signos de consolidación del séptimo arco costal anterior izquierdo. Cambios degenerativos de la columna dorsal.

Impresión:
Pequeño nódulo pulmonar derecho de naturaleza determinada. Ateromatosis aortocoronaria y de troncos supraaórticos.